Hallazgos:
Árbol traqueo-bronquial principal permeable. Pulmones sin imágenes de condensación ni nódulos sospechosos. Finas bandas atelectásicas en el lóbulo inferior izquierdo. Superficies pleurales y pericardio sin alteraciones. Corazón levemente aumentado de tamaño a expensas de la aurícula izquierda. Calcificaciones coronarias extensas, con stent en arteria DA y calcificaciones escasas en el plano valvular aórtico. Grandes vasos mediastínicos de trayecto y calibre normales. El tronco de la arteria pulmonar mide 25 mm. Ateromatosis cálcica del arco aórtico y aorta descendente. No se observa calcificaciones de la aorta ascendente. No se observan linfonodos mediastínicos aumentados de tamaño. Pequeño foco de enostosis en la glenoides izquierda. No se identifican lesiones óseas de aspecto agresivo. Nódulos tiroideos izquierdos calcificados.

Impresión:
Ateromatosis aortocoronaria. Nódulos tiroideos izquierdos.